HALLAZGOS:
La aorta torácica es de calibre normal (29 mm ) porción ascendente y 24 mm descendente, la aorta ascendente no muestra calcificaciones. Hay leve calcificación del arco predominando en su cara inferior. La aorta descendente presenta calcificación moderada. No se verifica estructuras vasculares ni cámaras cardíacas en contacto con la pared posterior del esternón. No observo masas ni adenopatías mediastínicas. Calcificación severa de los tres vasos coronarios. Tráquea y vía aérea central permeables. Opacidades pulmonares parcialmente calcificadas de aspecto cicatricial en el segmento basal y lateral del lóbulo inferior derecho, opacidades hipo ventilatorias bi basales. Los cortes abdominales muestran quiste renal derecho

IMPRESIÓN:
Ateromatosis aorto coronaria. Quiste renal derecho.